Informe de TC de tórax
Descripción de hallazgos: Nódulo de 4 mm de diámetro en el segmento anterior del lóbulo superior derecho, sin variaciones. Árbol tráqueo bronquial principal permeable. Linfonodos mediastínicos menores de 10 mm en el eje menor. Estructuras vasculares mediastínicas sin alteraciones. Ateromatosis aórtica. No se observan linfonodos hiliares o mediastínicos aumentados de tamaño, sólo un linfonodo prominente paraaórtico izquierdo, de 8 mm, sin variación. Cateter de quimioterapia con su extremo distal en vena cava superior.